TC de tórax
Hallazgos: Aorta torácica de calibre normal, con placa ateromatosa de superficie irregular en el arco aórtico y aorta descendente. Arteria pulmonar de calibre normal y permeable. No observo adenopatías mediastínicas. Corazón de tamaño normal, sin alteraciones pericárdicas. No hay derrame pleural. No se han hecho evidentes nuevos nódulos pulmonares, persisten los múltiples nódulos cisurales tanto en cisura mayor como menor a derecha en similar número y tamaño que en estudio previo, en particular los dos nódulos de la cisura menor (imagen 111) y el nódulo de la cisura mayor (imagen 117), permanecen estables y miden 4 -5 mm. No observo evidencias de enfermedad intersticial. Persisten lesiones óseas escleróticas múltiples, en similar cuantía que en estudio previo.
Impresión: Control de neoplasia de próstata sin variación significativa respecto a control previo. Múltiples nódulos pericisurales a derecha y lesiones escleróticas óseas. Placa ateromatosa de alto riesgo en el arco aórtico, estable. INFORME PACIENTE PROTOCOLO SEGÚN RECIST LESIONES TARGET No Hay. LESIONES NO TARGET Nº Órgano Subsitio 1 nodulos cisurales pulmon derecho Presente 2 lesiones escleroticas huesos Presente LESIONES NUEVAS No hay